Informe de TC de tórax
Hallazgos: Árbol traqueobronquial principal permeable. No se observan focos de condensación pulmonares ni nódulos de aspecto sospechoso. Atelectasias subsegmentaria basal izquierda. Superficie pleural y pericardio sin alteraciones. Corazón de tamaño normal. Grandes vasos mediastínicos de trayecto calibre normal. Adenopatía paratraqueal inferior izquierda de 12 mm en su eje menor. No se observan lesiones óseas de aspecto agresivo.
Impresión: Adenopatía paratraqueal inferior izquierda.